Informe de TC de tórax

Hallazgos:
Árbol tráqueo-bronquial principal permeable. Grandes vasos mediastínicos de trayecto y calibre normal. Vena cava izquierda persistente que drena en seno coronario. Derrame pleural bilateral de moderada cuantía. Focos de condensación periféricos en ambos lobulos inferiores, adyacentes a los derrames antes mencionados. No se observa linfonodos mediastínicos aumentados de tamaño. Corazón de tamaño normal. Nódulos tiroideos hipodensos, el mayor de 3,6 cm en el lobulo izquierdo.

Impresión diagnóstica:
Focos de condensación en los lobulos inferiores (posiblemente por atelectasia pasiva secundaria a los derrames pleurales). Vena cava izquierda persistente. Bocio multinodular